Informe de TC de tórax

Descripción de hallazgos:
Árbol traqueo-bronquial principal permeable, con pequeños focos densos sugerentes de secreciones traqueales. Parénquima pulmonar sin imágenes de condensación. Bandas atelectásicas en segmentos basales posteriores en forma bilateral. No hay derrame pericárdico. Derrame pleural laminar derecho, sin evidencia de contenido hemático. Corazón de tamaño normal. Grandes vasos mediastínicos de trayecto y calibre normales. Escasas calcificaciones parietales aórticas. No se observan linfonodos mediastínicos aumentados de tamaño. Fractura en arco posterior derecho de la novena costilla, con segmentos no desplazados.

Impresión diagnóstica:
Fractura no desplazada del arco posterior de la novena costilla derecha. Derrame pleural laminar derecho. Bandas atelectásicas en segmentos basales posteriores. Ateromatosis cálcica aórtica.